Informe de TC de tórax
Descripción de hallazgos: Vía aérea principal permeable. El nódulo bilobulado del segmento superior del lóbulo inferior derecho mide actualmente 5 mm, sin cambios significativos respecto a examen previo. No se observa otros nódulos pulmonares. Tenues densidades lineales pleurales, sin cambios respecto a examen previo, pueden ser de origen de hipoventilatorio. Superficies pleurales lisas. No hay derrame pleural. Corazón de tamaño normal. Grandes vasos del mediastino de calibre normal. No se observa adenopatías mediastínicas. Nódulo hipodenso tiroideo izquierdo de 25 mm. No se observa lesiones óseas de aspecto agresivo. Disminución difusa de la densidad hepática.
Impresión: Nódulo pulmonar del lóbulo inferior derecho, sin cambios. Nódulo tiroideo izquierdo. Esteatosis hepática.